TOMOGRAFÍA COMPUTADA DE TÓRAX

DESCRIPCIÓN DE HALLAZGOS:
Árbol tráqueo-bronquial principal permeable. Grandes vasos mediastínicos de trayecto y calibre normal. Cateter yugular derecho con su extremo distal en aurícula derecha. Areas de atenuación en vidrio esmerilado en ambos pulmones, con discreto predominio de compromiso de los lóbulos superiores. No se observa derrame pleural. No se observa linfonodos mediastínicos aumentados de tamaño. Corazón de tamaño normal.

IMPRESIÓN:
Los hallazgos descritos son compatibles con hemorragia alveolar en el contexto de una Enfermedad de Wegener.